Tomografía computada de tórax

Descripción de hallazgos:
Árbol traqueo-bronquial principal permeable. Engrosamiento bronquial y leve dilatación bronquial en el lóbulo inferior izquierdo, sin cambios. Disminución de la vascularización en los segmentos basales del lóbulo inferior izquierdo. No se observa imágenes de condensación. Nódulo pulmonar de 8 mm en segmento basal posterior del LID (imagen 241), sin cambios. Pequeños nódulos bilaterales de hasta 3 mm, sin cambios. No han aparecido nuevos nódulos. Superficies pleurales y pericardio sin alteraciones. Corazón de tamaño normal. Grandes vasos mediastínicos de trayecto y calibre normales. No se observa linfonodos mediastínicos aumentados de tamaño. Esqueleto torácico sin lesiones traumáticas ni infiltrativas evidentes. Reservorio de quimioterapia en región pectoral derecha, con extremo distal insinuado en aurícula derecha. Pequeña hernia hiatal por deslizamiento.

Impresión diagnóstica:
Nódulos pulmonares bilaterales, sin cambios. Bronquiectasias cilíndricas basales izquierdas y cambios obstructivos de la vía aérea distal.